Tomografía computada de tórax
Hallazgos: Se obtiene contraste adecuado de la arteria pulmonar y sus ramas. Tronco de la arteria pulmonar de calibre normal. Defectos de llene en ramas segmentarias y subsegmentarias de ambos lobulos inferiores y lobulo superior izquierdo. Cámaras cardiacas de tamaño normal. Relación VD/VI menor a 1. Densidad focal de 10 mm en el segmento superior del lobulo inferior izquierdo, con algunas prolongaciones lineales hacia la superificie pleural. No se observa foco de condensación. No se observa derrame pleural.